TC DE TÓRAX
HALLAZGOS: Examen con artefacto de movimiento, y pulmones con poca insuflación, presenta buena opacificación de la arteria pulmonar y sus ramas. No se observan defectos de llene en el árbol arterial pulmonar compatibles con trombos. Tronco de la arteria pulmonar de 33 mm de diámetro. Corazón aumentado de tamaño, con relación VD/VI < 1. Pericardio sin alteraciones. Grandes vasos mediastínicos de trayecto y calibre normales. No se observan linfonodos mediastínicos aumentados de tamaño. Derrame pleural laminar derecho. Atelectasias pasivas bibasales. Árbol traqueo-bronquial principal permeable. Pulmones sin imágenes de condensación ni nódulos sospechosos. Extensas opacidades en vidrio esmerilado bilaterales. Esqueleto torácico sin lesiones traumáticas ni destructivas evidentes.
IMPRESIÓN: Examen sin evidencias de tromboembolismo pulmonar. Cardiomegalia. Signos de hipertensión pulmonar. Derrame pleural laminar derecho. Opacidades bilaterales en vidrio esmerilado. Pueden corresponder a ocupación alveolar por congestión, cambios inflamatorios, o bien reflejar escasa insuflación pulmonar. Correlacionar clínicamente.